Informe de TC de tórax
Descripción de hallazgos: Examen técnicamente adecuado, con buena opacificación de la arteria pulmonar y sus ramas. No se observan defectos de llene en el árbol arterial pulmonar compatibles con trombos. Tronco de la arteria pulmonar de 24 mm de diámetro. Cámaras cardiacas de tamaño conservado, con relación VD/VI < 1. Grandes vasos mediastínicos sin alteraciones. No se observan linfonodos mediastínicos aumentados de tamaño. Tejido tímico en mediastino anterior. Superficies pleurales y pericardio sin alteraciones. Árbol traqueo-bronquial principal permeable. Pulmones levemente hipoinsuflados, sin imágenes de condensación ni nódulos. Atelectasias subsegmentarias en ambas bases pulmonares, mayores a derecha. Esqueleto torácico sin lesiones traumáticas ni infiltrativas evidentes. Incidentalmente se observa una lesión densa redondeada de la cola pancreática que mide 29 x 26 mm, no visualizable en radiografia contemporánea.
Impresión diagnóstica: Examen sin evidencias de tromboembolismo pulmonar. Atelectasias subsegmentarias bibasales, mayores a derecha. Lesión de la cola pancreática, densa no visualizable en radiografia conteporanea que podría corresponder a lesión de los islotes Se sugiere estudiar dirigidamente.